Tomografía computada de tórax

Descripción de hallazgos:
Árbol tráqueo-bronquial principal permeable. Grandes vasos mediastínicos de trayecto y calibre normales. Atelectasia de lóbulo inferior izquierdo y de la língula asociado a extenso derrame y engrosamiento nodular de la pleura izquierda. En campo pulmonar derecho se observan múltiples nódulos, el mayor de 12 mm en segmento basal lateral. También se observa en el mismo segmento un conglomerado de nódulos que mide 31 mm aproximadamente Adenopatía retrotraqueal superior de 36 mm. Corazón de tamaño normal.

Impresión:
Engrosamiento pleural nodular izquierdo y nódulos pulmonares derechos compatibles con metástasis. Se sugiere estudio histológico. Extenso derrame pleural izquierdo. Adenopatía mediastínica.